TOMOGRAFÍA COMPUTADA DE TÓRAX
HALLAZGOS: Vía aérea principal permeable, con algunas secreciones en la tráquea proximal. No se observa focos de condensación ni nódulos pulmonares de carácter sospechoso. Nodulillos pulmonares derechos (4) periféricos de hasta 3 mm. Bandas atelectásicas en los lóbulos inferiores. Grandes vasos mediastínicos permeables y de calibre normal. Corazón de tamaño normal. No se observa derrame pericárdico. No se observaron adenopatías ni derrame pleural. Sin lesiones óseas de carácter agresivo.
IMPRESIÓN: Atelectasias bibasales.